Descripción de hallazgos: Examen técnicamente adecuado, con buena opacificación de la arteria pulmonar y sus ramas. Defecto de llene central que compromete la rama del lóbulo inferior derecho de la arteria pulmonar. Aumento de tamaño del ventrículo derecho, con relación VD/VI mayor a 1. Tronco de la arteria pulmonar de 25 mm de diámetro. Resto de los grandes vasos mediastínicos sin alteraciones. Árbol traqueo-bronquial principal permeable. Bandas atelectásicas subsegmentarias bibasales y del segmento medial del lóbulo medio. No se observan focos de condensación ni nódulos sospechosos. Imagen quística aislada de 11 mm en el lóbulo inferior izquierdo, inespecífica. No se observan linfonodos mediastínicos aumentados de tamaño. Superficies pleurales y pericardio sin alteraciones. Esqueleto torácico sin lesiones traumáticas ni infiltrativas evidentes. Cambios degenerativos de la columna dorsal.
Impresión diagnóstica: Tromboembolismo pulmonar agudo con signos de sobrecarga ventricular derecha.